TC DE TÓRAX

HALLAZGOS:
Artefacto por movimiento respiratorio y cardíaco, que degrada la calidad de imagen. Aorta torácica de calibre conservado, con placas de ateroma parcialmente calcificadas parietales. No se observa flap de disección, hematoma intramural ni cambios inflamatorios perivasculares. Orígenes de los troncos supraaórticos, tronco celíaco, arteria mesentérica superior y arterias renales permeables. Tronco de la arteria pulmonar de calibre normal, sin defectos de llene en sus ramas principales. Leve dilatación de arterias bronquiales desde la aorta descendente proximal, hasta 2 mm. Corazón de tamaño conservado. No se observa derrame pericárdico. Calcificación del anillo mitral. No se observa derrame pleural. Nódulos tiroideos derechos. Linfonodos mediastínicos de tamaño normal. Vía aérea principal permeable. Bronquiectasias cilíndricas en los lóbulos superiores, lóbulo medio y, en menor medida, en los lóbulos inferiores, asociadas a engrosamiento bronquial e impactaciones mucosas, así como pequeños focos de relleno alveolar en la regiones anteriores de los lóbulos superiores y segmento medial del lóbulo medio. Estos cambios se acompañan de nódulos de distribución centrolobulillar en segmento posterior del lóbulo superior derecho y anterior del lóbulo superior izquierdo. No se observa nódulos sospechosos. Acentuados cambios degenerativos glenohumerales bilaterales, de predominio derecho. No se observa lesiones óseas infiltrativas. Nódulo sólido suprarrenal izquierdo de 27 mm. Lesión quística de relación a la cola del páncreas de aproximadamente 26 mm.

IMPRESIÓN:
Bronquiectasias bilaterales, pequeños focos de relleno alveolar en lóbulos superiores y signos de bronquiolitis infecciosa bilateral. Ateromatosis aórtica. Leve dilatación de arterias bronquiales. Nódulos tiroideos derechos. Nódulo sólido suprarrenal izquierdo, de naturaleza indeterminada. Lesión quística en la cola pancreática.